Informe de TC de tórax
Hallazgos: Examen técnicamente adecuado, con buena opacificación de la arteria pulmonar y sus ramas. No se observan defectos de llene en el árbol arterial pulmonar compatibles con trombos. Tronco de la arteria pulmonar de 22 mm de diámetro. Cámaras cardiacas de tamaño conservado, con relación VD/VI < 1. Grandes vasos mediastínicos sin alteraciones. Ateromatosis aórtica. No se observan linfonodos mediastínicos aumentados de tamaño. Superficies pleurales y pericardio sin alteraciones. Árbol traqueo-bronquial principal permeable. No se observan imágenes de condensación ni nódulos mayores a 4 mm. Atelectasias subsegmentarias bibasales Esqueleto torácico sin lesiones traumáticas ni infiltrativas evidentes. Prominentes linfonodos supraclaviculares bilaterales, de hasta 9 mm. en su eje menor y adenopatías axilares bilaterales. Nódulo tiroideo hipodenso de 8 mm, en relación al istmo, el cual se puede caracterizar de mejor manera con ultrasonido.
Impresión diagnóstica: Examen sin evidencias de tromboembolismo pulmonar. Ateromatosis aórtica. Adenopatías axilares bilaterales.